Antecedentes clínicos:
Cáncer gástrico. Se dispone imágenes del 30 de mayo de 2019 para comparar.

Descripción de hallazgos:
Árbol traqueobronquial principal permeable. Persisten opacidades de impactación mucosa, engrosamiento bronquial y vidrio esmerilado periibronquial en el segmento anterior del lóbulo superior derecho levemente similar que en el estudio previo. Ha aparecido un pequeño nódulo en esta zona de 4 mm (imagen 159) No se observa focos de condensación ni nódulos pulmonares de aspecto sospechoso No se observa derrame pleural ni engrosamientos pleurales. Grandes vasos mediastínicos de calibre normal. Ateromatosis cálcica aórtica. Corazón de tamaño normal, sin derrame pericárdico. Linfonodos prevasculares prominentes, sin cambios. No se observan linfonodos mayores de 10 mm. Tiroides aumentada tamaño, con nódulos hipodensos de hasta 15 mm. No se observa lesiones óseas sospechosas.

Impresión diagnóstica:
Impactación mucosa y leves cambios inflamatorios peribronquiales en el LSD similares al estudio anterior. Pequeño nódulo en esta zona no presente en estudio previos. Ateromatosis aórtica. Bocio nodular.